Informe de TC de tórax

Hallazgos:
Arbol tráqueo bronquial principal permeable. Estructuras vasculares mediastínicas sin alteraciones. Cámaras cardíacas de tamaño normal. Nódulo pulmonar de 3 mm en segmento apicoposterior del lóbulo superior izquierdo, sin variaciones. Dos nódulos pulmonares de 2 y 3 mm en segmento superior del lóbulo inferior izquierdo, sin variaciones. No han aparecido nuevos nodulos pulmonares. Derrame pleural izquierdo laminar.